TC de tórax
Hallazgos: Válvula aórtica bicúspide con un rafe calcificado entre el velo coronario derecho y el izquierdo. Moderado engrosamiento y leve calcificación de los velos. Los diámetros de la raíz aórtica son: Anillo 21 Senos 39 Unión seno tubular 30. La aorta ascendente tubular se presenta dilatada, alcanzando 47 mm en el tercio medio. El arco aórtico proximal mide 37 mm, el arco trasverso 30 mm, y el arco distal 24 mm. La aorta descendente torácica presenta un diámetro homogéneo de 20 mm. Ateromatosis cálcica con placas parcialmente calcificadas, de superficie irregular en arco y segmento descendente. Las arterias innominada y carótida izquierda presentan origen conjunto desde el arco, hay leve estenosis por placa calcificada en el trayecto proximal de la subclavia izquierda. Arteria pulmonar de calibre normal. Vía aérea central permeable. Bronquiectasias cilíndricas en segmentos basales de ambos lóbulos inferiores. Leve enfisema pulmonar, zona de fibrosis cortical, escasa panalización hacia lóbulos inferiores.
Impresión diagnóstica: Dilatación de la aorta ascendente tubular y arco proximal con diámetro máximo 47 mm. Válvula aórtica bicúspide, con esclerosis cálcica. Ateromatosis de la aorta torácica. El segmento visible la aorta abdominal presenta ateromatosis con placa calcificada circunferencial y estenosis relativa moderada del segmento infra renal. Estenosis de la aorta infra renal.